Hallazgos:
Vía aérea principal permeable. Mínimo enfisema centroacinar. No se observan focos de condensación ni nódulos sospechosos. Bandas atelectásicas bilaterales en los lóbulos inferiores, língula y lóbulo superior derecho. No se observa derrame pleural. Corazón de tamaño normal. Leve derrame pericárdico. Ateromatosis coronaria. Electrodos epicárdicos. Grandes vasos mediastínicos de calibre normal. Ateromatosis aórtica y de vasos supraaórticos. No se observan adenopatías hiliares ni mediastínicas. No se identifican lesiones óseas de aspecto agresivo. Cambios degenerativos de la columna dorsal. Alambres de esternotomía continuos, bien alineados. Tiroides levemente aumentada de tamaño. Cambios morfológicos sugerentes de daño hepático crónico

Impresión diagnóstica:
M{inimo enfisema pulmonar. Leve derrame pericárdico. Ateromatosis aortocoronaria y de vasos supraaórticos. Algunos signos de daño hepático crónico.